TOMOGRAFÍA COMPUTADA DE TÓRAX
HALLAZGOS: Vía aérea principal permeable. Atelectasia completa del lóbulo inferior izquierdo y parcial del lóbulo inferior derecho. Mínimo engrosamiento septal liso en el lóbulo superior izquierdo. No se observa nódulos pulmonares de carácter sospechoso ni focos de condensación. Derrame pleural leve bilateral mayor a izquierda. Tiroides heterogénea, con algunos nódulos. Grandes vasos mediastínicos permeables. Aumento de calibre del tronco de la arteria pulmonar, mide 40 mm. No se observa trombos en sus ramas centrales. Las ramas periféricas de la arteria pulmonar están dilatadas y tortuosas, especialmente en los lóbulos inferiores. Dilatación de arterias bronquiales, intercostales y mamarias. Corazón de tamaño normal, leve derrame pericárdico. Drenaje venoso sistémico y pulmonar normal. Alteración difusa de la densidad ósea, en contexto de enfermedad renal crónica. Catéter central de inserción periférica a derecha con extremo distal en vena braquiocefálica derecha.
IMPRESIÓN DIAGNÓSTICA: Atelectasia de lóbulos inferiores. Leve derrame pleural bilateral mayor a izquierda y leve derrame pericárdico. Signos de hipertensión pulmonar. Vasodilatación pulmonar periférica que puede estar en contexto de síndrome hepatopulmonar. Nódulos tiroideos.